TC DE TÓRAX

HALLAZGOS:
Aumento de tamaño de algunas imágenes de condensación que comprometen el lóbulo superior derecho y lóbulo inferior izquierdo. Algunas opacidades nodulares centrolobulillares en lóbulo superior derecho, actualmente corresponden a focos de relleno alveolar. Los focos de condensación del lóbulo medio y del lóbulo inferior derecho, permanecen sin variación significativa. Leve mayor compromiso atelectásico de ambas bases pulmonares. Leve aumento del derrame pleural izquierdo, persistiendo a derecha de similar cuantía. Tráquea y bronquios principales permeables. Bronquiectasias y lesiones de aspecto residual en lóbulos superiores, sin cambios Corazón de tamaño normal. Tenues calcificaciones en vasos coronarios. No se observa derrame pericárdico. Ateromatosis mixta aórtica y de vasos supraaórticos. Linfonodos mediastínicos de menores de 10 mm. Vía venosa central izquierda, con extremo distal en aurícula derecha.

IMPRESIÓN:
Neumonía multifocal, que ha aumentado con respecto a control previo, en particular en lóbulo superior derecho y lóbulo inferior izquierdo. Leve derrame pleural bilateral. Resto sin cambios significativos.